TOMOGRAFÍA COMPUTADA DE TÓRAX
DESCRIPCIÓN DE HALLAZGOS: Árbol traqueo bronquial principal permeable. No se observan imágenes de condensación. Pequeños nódulos pulmonares, de 2 mm en segmento anterior del lóbulo superior derecho y de 4 mm en segmento ápico-posterior del lóbulo superior izquierdo. Escaso enfisema centro-lobulillar. Engrosamiento y dilatación de bronquios en segmento anterior del lóbulo superior izquierdo, compatible con bronquiectasias. Áreas en vidrio esmerilado en segmento superior y posterior del lóbulo inferior derecho, en relación a osteofitos vertebrales prominentes. Banda atelectásica del segmento medial del lóbulo medio. No se observa derrame pleural ni neumotórax. Aorta ascendente mide 28mm. El tronco de la arteria pulmonar mide 24 mm. Algunas placas de ateroma calcificadas aórticas. Calcificaciones en arterias coronarias, stent en rama DA. Corazón de tamaño normal. No se observa derrame pericárdico. Linfonodos mediastínicos de tamaño normal.
IMPRESIÓN DIAGNÓSTICA: Pequeños nódulos pulmonares de carácter inespecífico. Ateromatosis cálcica de arterias coronarias. Bronquiectasia aislada LSI.